Informe de TC de tórax

Hallazgos:
Tráquea y bronquios principales permeables. Leve engrosamiento de las paredes bronquiales y fenómenos de impactación mucosa en la vía aérea periférica. Asimetría en los campos pulmonares, con pulmón derecho de menor volumen, el cual presenta extensas bronquiectasias y bronquioloectasias por tracción, asociadas a opacidades reticulares y focos de panalización de predominio periférico, sin un claro gradiente cráneo-caudal. El pulmón izquierdo también presenta algunas bronquioloectasias por tracción y opacidades reticulares de menor cuantía que su contralateral, asociado a densidades micronodulares difusas de predominio en los lóbulos superiores y algunos lobulillos de menor densidad sugerentes de atrapamiento aéreo. Pequeños focos de relleno alveolar en la periferia del pulmón izquierdo. Algunas imágenes quísticas pulmonares derechas, la mayor en el lóbulo superior de 43 mm. No se observa derrame pleural ni neumorótrax. Grandes vasos mediastínicos de calibre conservado, el tronco de la arteria pulmonar mide 29 mm. Placas de ateromas parietales calcificadas aórticas. Corazón de tamaño normal. Calcificaciones en arterias coronarias. Linfonodos mediastínicos aumentados de tamaño, hasta 18 mm en la región paratraqueal superior derecha. Pequeña hernia hiatal por deslizamiento.

Impresión:
Enfermedad pulmonar difusa fibrótica. Signos de enfermedad en la vía aérea, especialmente a izquierda. Ateromatosis cálcica aórtica y de arterias coronarias.